Informe de TC de tórax

Descripción de hallazgos:
Examen técnicamente adecuado, con buena opacificación de la arteria pulmonar y sus ramas. No se observa defectos de llene en el árbol arterial pulmonar compatibles con trombos. Tronco de la arteria pulmonar de 20 mm de diámetro. Cámaras cardiacas de tamaño conservado, con relación VD/VI < 1. Aumento de grosor de las paredes del VI. Prótesis valvular aórtica y mitral. Cambios postquirúrgicos en la aorta ascendente y en el istmo aórtico. No se observa linfonodos mediastínicos aumentados de tamaño. Moderada cantidad líquido pericárdico y en el mediastino anterior, con algunas burbujas de gas a aisladas, posiblemente en contexto postquirúrgico, sin delimitarse colecciones. Moderado derrame pleural bilateral, mayor a derecha, de densidad líquida y sin signos de loculación. Leve neumotórax derecho. Árbol traqueo-bronquial principal permeable. Atelectasias parciales de los lóbulos inferiores. No se observa nódulos pulmonares sospechosos. Cambios quirúrgicos de esternotomía, con alambres finos y bien alineados, sin signos de osteólisis. Electrodos epicárdicos. Sin lesiones óseas de carácter agresivo. Calcificaciones perihumerales izquierdas.

Impresión:
Examen sin evidencias de tromboembolismo pulmonar. Moderado derrame pericárdico y cambios de aspecto postquirúrgico en el mediastino anterior. Moderado derrame pleural bilateral, mayor derecha. Leve neumotórax derecho. Atelectasias parciales bibasales.